Antecedentes clínicos: Neoplasia gástrica.
Hallazgos: Tráquea y bronquios permeables. Engrosamiento de paredes bronquiales y secreciones. Parénquima: Sin focos de condensación. Nódulo de 6 mm en el lóbulo superior derecho. Pleura normal. Aorta torácica trayecto y calibre normal. Placas de ateroma parietales. Arteria pulmonar de calibre conservado. Corazón normal. Linfonodos mediastínicos e hiliares levemente aumentados de tamaño de hasta 10 mm. Linfonodos intrapulmonares derechos aumentados de tamaño. Estructura ósea: cambios degenerativos de columna. Pared torácica: Sin lesiones.
Impresión: Pequeño nódulo superior derecho inespecífico. Signos inflamatorios bronquiales. Ganglios mediastínicos e hiliares bilaterales aumentados de tamaño.